Tomografía computada de tórax

Hallazgos:
Árbol tráqueo-bronquial principal permeable. Pulmones bien insuflados, sin imágenes de condensación ni nódulos. Bandas de aspecto atelectásico bilateral. Derrame pleural laminar derecho. Grandes vasos mediastínicos de trayecto y calibre normal. Ateromatosis del arco aórtico y de la aorta descendente. No se observa linfonodos mediastínicos aumentados de tamaño. Corazón de tamaño normal.

Impresión:
Opacidades lineales atelectásicas subsegmentarias. Derrame pleural laminar en ambas bases. Ateromatosis aórtica.